TC de tórax

Descripción de hallazgos:
Traquea permeable. Pulmones adecuadamente insuflados, presentan múltiples opacidades de relleno alveolar difusas, de predominio peribronquiales y mayor hacia el lóbulo superior derecho e inferior izquierdo., asociados aengrosamiento del intersticio peribroncovascular. Quiste basal izquierdo de 17 mm. Superficies pleurales y pericardio sin alteraciones. Corazón de tamaño normal. Grandes vasos mediastínicos de trayecto y calibre normales. Adenopatías mediastínicas paratraqueales superiores e inferiores, en ventana aortopulmonar, subcarinales, paraesofagicas e hiliares bilaterales. Esqueleto torácico sin lesiones.

Impresión:
Los hallazgos en el parénquima pulmonar son sugerentes de condensaciones multifocales sugerentes de origen infeccioso, pueden estar en contexto de patología de base, considerar infección por oportunistas dentro del diagnostico diferencial. Adenopatías mediastínicas e hiliares bilaterales.